TOMOGRAFÍA COMPUTADA DE TÓRAX

HALLAZGOS:
Árbol tráqueo-bronquial principal permeable. Se observan múltiples condensaciones nodulares rodeadas por opacidades en vidrio esmerilado en ambos lóbulos superiores y segmentos superiores de lóbulos inferiores de predominio central, mayores a izquierda donde tienden a confluir. No hay lesiones cavitadas. Leve derrame pleural bilateral asociado a condensaciones atelectásicas de segmentos basales. Imagen quística de 11 mm en segmento lingular inferior, sin cambios. Grandes vasos mediastínicos de trayecto y calibre normal. Numerosos linfonodos paratraqueales superior izquierdo, inferior derecho y subcarinales de hasta 9 mm. Corazón de tamaño normal. Leve cantidad de líquido pericárdico, sin cambios. Catéter venoso subclavio derecho con extremo en vena cava superior.

IMPRESIÓN:
Múltiples condensaciones nodulares asociadas asociadas a opacidad en vidrio esmerilado de predominio en lóbulo superior izquierdo de aspecto inflamatorio infeccioso. Considerar como posibilidad etiológica infección por hongos. Leve derrame pleural bilateral asociado condensaciones atelectásicas bibasales. Leve derrame pericárdico.